Hallazgos: Vía aérea principal permeable, con secreciones en tráquea y bronquio fuente derecho. Ha aparecido derrame pleural bilateral leve, mayor a izquierda. Atelectasia parcial de los lóbulos inferiores. Grandes vasos mediastínicos permeables. Colección de alta densidad que rodea la vena yugular interna derecha, comprimiéndola hasta dejar un lumen filiforme previo de la confluencia yugulo-subclavia, desciende hasta el mediastino visceral a la altura de la emergencia los troncos supraaórticos, espesor máximo de 15 mm. Otra imagen similar más pequeña de 6 mm de espesor en un trayecto corto en relación a la vena yugular interna izquierda. Se ha instalado catéter central yugular izquierdo con extremo distal en vena cava superior. Sonda enteral avanzada a estómago. No se observaron adenopatías. Aumento de tamaño de la glándula tiroides. Resto del estudio sin nuevos hallazgos relevantes que consignar.
Impresión: Derrame pleural bilateral leve, mayor a izquierda. Hematomas adyacentes a venas yugulares internas, de mayor tamaño a derecha, este último con extensión mediastínica.